TOMOGRAFÍA COMPUTADA DE TÓRAX
HALLAZGOS: Tráquea y bronquios permeables, de calibre conservado. Parénquima pulmonar de estructura normal, sin focos de condensación ni nódulos sospechosos. No se observa derrame pleural. Grandes vasos mediastínicos de trayecto y calibre conservados. Corazón de tamaño normal. Pericardio sin alteraciones. Linfonodos hiliares y mediastínicos de tamaño normal. Glándula tiroides de estructura heterogénea, con un pequeño nódulo izquierdo de 5 mm. No se observan lesiones óseas destructivas.
IMPRESIÓN DIAGNÓSTICA: Tomografía de tórax sin hallazgos significativos. Pequeño nódulo tiroídeo izquierdo como hallazgo incidental.